Informe de TC de tórax
Hallazgos: Examen técnicamente adecuado, con buena opacificación de la arteria pulmonar y sus ramas. No se observan defectos de llene en el árbol arterial pulmonar compatibles con trombos. Tronco de la arteria pulmonar de 24 mm de diámetro. Cámaras cardiacas de tamaño conservado, con relación VD/VI < 1. Grandes vasos mediastínicos de calibre y trayecto conservados. Leve ateromatosis cálcica en aorta ascendente. Adenopatía mediastínica paratraqueal inferior izquierda e hiliar derecha, ambas de 10 mm. Los restantes linfonodos mediastínicos no presentan cambios significativos de tamaño. Leve derrame pericárdico. No se observa derrame pleural. Árbol traqueo-bronquial principal permeable. Moderado enfisema centrolobulillar y paraseptal de predominio en lóbulos superiores, sin cambios significativos. Pequeño foco de relleno alveolar peribronquial asociado a impactación mucosa del segmento posterior del lóbulo superior derecho. Opacidad pleuropulmonar apical derecha de aspecto cicatricial, sin cambios. No han aparecido nuevos nódulos pulmonares mayores de 5 mm. En examen actual no se identifican los pequeños nódulos pulmonares de 3 mm de los segmentos basal lateral del lóbulo inferior derecho y basal lateral del lóbulo inferior izquierdo. No han aparecido nuevos nódulos pulmonares mayores de 5 mm. Esqueleto torácico sin lesiones traumáticas ni destructivas evidentes. Resto del examen sin nuevos hallazgos de relevancia para consignar.
Impresión diagnóstica: Examen sin evidencias de tromboembolismo pulmonar. Pequeño foco de relleno alveolar e impactación mucosa en el lóbulo superior derecho, de posible origen inflamatorio-infeccioso. Enfisema pulmonar moderado. Leve derrame pericárdico.